DESCRIPCIÓN DE HALLAZGOS: Tráquea y bronquios principales permeables. Engrosamiento bronquial difuso, secreciones bronquiales y algunos tapones mucosos distales en los lóbulos inferiores. Foco de relleno alveolar periférico nodulares en segmento basal posterior del lóbulo inferior derecho y otro más pequeño en el segmento basal posterior del lóbulo inferior derecho. Tenues opacidades en vidrio esmerilado peribroncovasculares pequeñas en todo los lóbulos pulmonares. Opacidad pulmonar focal peribroncovascular subsólida asociada a leve dilatación bronquiolar en el segmento basal posterior del lóbulo inferior derecho de aproximadamente 23 mm (imagen 276). Enfisema paraseptal sustancial y centroacinar moderado. No se observa derrame pleural. No se identifican adenopatías mediastínicas ni hiliares. Corazón aumentado de tamaño. No se visualiza derrame pericárdico. Grandes vasos mediastínicos de calibre conservado. Ateromatosis cálcica de troncos supraaórticos y aorta. Cambios degenerativos vertebrales, con acentuada incurvación escoliótica de columna dorsal de convexidad derecha, que determina deformidad de la caja torácica. No se observa lesiones óseas de aspecto agresivo. Nódulo hipodenso cortical renal izquierdo de 18 mm y lesiones focales hepáticas pequeñas hipodensas.
IMPRESIÓN: Focos de relleno alveolar y vidrio esmerilado bilaterales, que pueden ser de origen inflamatorio. Opacidad pulmonar focal subsólida basal derecha de naturaleza indeterminada. Se sugiere controlar en tres a seis meses. Extenso enfisema pulmonar. Ateromatosis aórtica. Cardiomegalia.